HALLAZGOS:
Árbol traqueo-bronquial principal permeable. Pulmones adecuadamente insuflados, sin imágenes de condensación ni nódulos sospechosos. Finas bandas atelectásicas subsegmentarias de ambos lóbulos inferiores. Pequeño foco aislado de vidrio esmerilado en el segmento superior del lóbulo inferior izquierdo. Superficies pleurales y pericardio sin alteraciones. Corazón de tamaño normal. Grandes vasos mediastínicos de trayecto y calibre normales. No se observan linfonodos mediastínicos aumentados de tamaño. Esqueleto torácico sin lesiones de aspecto agresivo. Linfonodo calcificado axilar izquierda.

IMPRESIÓN:
Pequeño foco aislado de vidrio esmerilado en el segmento superior del lóbulo inferior izquierdo, inespecífico para COVID 19.